DESCRIPCIÓN DE HALLAZGOS: Examen técnicamente adecuado, con buena opacificación de la arteria pulmonar. Defecto de llene luminal central, de aspecto agudo, en la arteria para el segmento basal medial del LID. Tronco de la arteria pulmonar de 40 mm. Aorta ascendente dilatada hasta 40 mm. Ateromas calcificados aórticos, supraaórticos y en las arterias coronarias. Corazón aumentado de tamaño, con relación VD/VI en valor límite y discreto abombamiento del septo interventricular, asociado a severo reflujo del medio de contraste hasta las venas hepáticas. Vía aérea principal permeable. Secreciones traqueales. Placas pleurales calcificadas bilaterales, sin cambios. Derrame pleural bilateral de moderada cuantía, asociado a atelectasia pasiva de lóbulos inferiores. Nódulo sólido del segmento posterior del LSD de aproximadamente 20 mm, sin cambios significativos. Ha aparecido un nódulo sólido de 13 mm en el segmento lingular inferior. No se observa adenopatías mediastínicas ni hiliares. Marcapasos en la región pectoral izquierda, con electrodos con extremos en aurícula y ventrículo derechos. Catéter venoso central yugular derecho, con extremo en la VCS. Incidentalmente se aprecia quistes hepáticos y signos de nefropatía crónica bilateral, sin cambios. Resto del estudio sin variaciones que consignar.
IMPRESIÓN: Tromboembolismo pulmonar segmentario de aspecto agudo en el segmento basal medial del LID. Signos de hipertensión pulmonar y sobrecarga ventricular derecha. Derrame pleural bilateral, con atelectasia pasiva de lóbulos inferiores. Nódulo pulmonar del lóbulo superior derecho, sin variaciones. Nódulo lingular no visible en examen previo. Enfermedad pleuropulmonar por asbesto, sin cambios. Severa ateromatosis aortocoronaria y de troncos supraaórticos. Cardiomegalia.